Descripción de hallazgos:
Tráquea y bronquios principales permeables. Parénquima pulmonar de volumen y arquitectura normales, presenta múltiples opacidades peribronquiales, algunas ramificadas, en ambos lóbulos inferiores mayor a derecha, que no eran evidentes en estudio previo, no se observa lesiones nodulares ni focos de consolidación. Quiste pulmonar de paredes finas levemente retráctil en segmento superior del lóbulo inferior izquierdo sin cambios. Corazón y vasos del mediastino de calibre y trayecto normal, no se demostró adenopatías mediastínicas, hiliares, ni supraclaviculares. Leve derrame pericárdico .

Impresión:
Leve derrame pericárdico. Focos de bronquiolitis en ambos lóbulos inferiores, no evidentes en estudio previo, sugerente de proceso inflamatorio - Infeccioso.